INFORME DE TC DE TÓRAX

HALLAZGOS:
Se compara con TAC previo del 03/07/2009. Se observa numerosos nódulos pulmones los que han aumentado de tamaño con respecto a tomografía previa, mucho de ellos se han excavado. También se observa aparición de numerosos nódulos pulmonares no visibles en TAC previo. Una de las lesiones pulmonares del lóbulo inferior derecho engloba parcialmente la arteria interlobar y comprime el bronquio del segmento superior del lóbulo inferior. También se observa una lesión endobronquial obliterando parcialmente el bronquio basal común del lóbulo inferior derecho, con amputación completa del bronquio del segmento basal medial. Importante aumento de tamaño de las adenopatías mediastínicas. Compresión de la vena cava superior por las adenopatías paratraqueales derechas, pero aun permeable. Adenopatías hiliares bilaterales, las que no eran visibles en examen previo. Lesión lítica expansiva en la séptima costilla derecha. Esta costilla presenta también una fractura en su arco posterior. En ambos hemitórax, pero particularmente en la base derecha, se observa lesiones nodulares periféricas con ángulo obtuso con respecto a la pared, que impresionan corresponder a metástasis pleurales. Derrame pleural de escasa cuantía a derecha. Trombosis de la vena tiroídea inferior derecha. Cámaras cardíacas de tamaño normal. Abundantes placas calcificadas en las arterias coronarias.

IMPRESIÓN:
Control de hipernefroma con aumento de tamaño de las lesiones metastásicas pulmonares y aparición de nuevas lesiones pulmonares. Aumento de las adenopatías mediastínicas y aparición de adenopatías hiliares . Metástasis costal derecha y metástasis pleurales. Metástasis endobronquial en el lóbulo inferior derecho.